TC de tórax
Hallazgos: Tráquea y bronquios principales permeables. Pulmones adecuadamente insuflados, sin focos de condensación. Nódulo pulmonar de 3 mm en el lóbulo inferior derecho (imagen 153). Pleura y pericardio sin alteraciones. Corazón de tamaño normal. Grandes vasos mediastínicos de calibre y trayecto normales. No se identifican linfonodos mediastínicos ni hiliares mayores a 10 mm. Esqueleto torácico sin lesiones óseas traumáticas ni destructivas.
Impresión diagnóstica: Pequeño nódulo pulmonar en el lóbulo inferior derecho, de naturaleza indeterminada.